Hallazgos:
Dilatación de la raíz aórtica y aorta ascendente, de similares características que en estudio previo. Orígenes de los troncos supraaórticos, tronco celíaco, arteria mesentérica superior y arterias renales permeables. Persiste flap de disección en la arteria mesentérica superior, sin cambios significativos. Algunas placas de ateroma parcialmente calcificadas aórticas y en arterias coronarias. Placa no calcificada de bordes regulares en la aorta ascendente, sin cambios. Medidas de la aorta (en fin de sístole): Segmento Medida (mm) Anillo valvular aórtico 24 x 19 Porción sinusal 48 x 46 x 45 Unión sino-tubular 49 x 52 Aorta ascendente 49 x 48 Arco aórtico transverso 39 x 33 Istmo 25 x 24 Aorta descendente 29 x 31 Aorta a la altura del tronco celíaco 25 x 26 Aorta a la altura de la arteria mesentérica superior 20 x 20 Aorta a la altura de las arterias renales 19 x 16 Aorta infrarrenal 18 x 19 Tronco de la arteria pulmonar de calibre normal, mide 21 mm de diámetro. Corazón de tamaño normal. No se identifica adenopatías mediastínicas. Superficies pleurales y pericardio sin alteraciones. Árbol traqueo-bronquial principal permeable. No se observa foco de condensación. Pequeños nódulos pulmonares derechos calcificados, benignos. No se observa nódulos sospechosos. Nódulos tiroideos hipodensos bilaterales, el mayor a derecha mide 7 mm. Esqueleto torácico sin lesiones traumáticas ni destructivas. Hígado con elevación difusa de atenuación compatible con esteatosis. Foco de adelgazamiento del parénquima en el riñón izquierdo de aspecto cicatricial. Quistes renales bilaterales de aspecto simple de hasta 15 mm.

Impresión:
Dilatación de raíz aórtica y aorta ascendente, estable respecto a estudios previos. Flap de disección de la arteria mesentérica superior, de similar extensión. Ateromatosis aorto-coronaria.